Hallazgos:
Se logra adecuado contraste a nivel de arteria pulmonar y sus ramas segmentarias. Se identifica defectos de llene endoluminales compatibles con trombos en arteria del segmento anterior del lóbulo superior derecho y segmento distal de arteria interlobar derecha. Arteria pulmonar de calibre normal, mide hasta 23 mm de diámetro máximo. La relación ventrículo derecho - ventrículo izquierdo es menor a 1 y no se observa desviación del tabique interventricular hacia la izquierda. Aorta toráxica, troncos arteriales supra aorticos y arteria pulmonar de calibre normales y permeables. Como variante anatómica se identifica arteria lusoria a derecha. Corazón de tamaño normal, sin derrame pericardico. Árbol tráqueo-bronquial principal de calibre normal y permeable. Pulmones bien insuflados. Patrón de vidrio esmerilado basal derecho. No hay derrame pleural ni neumotórax. No se observa linfonodos mediastínicos mayores a 10 mm.

Impresión diagnóstica:
Hallazgos compatibles con tromboembolismo pulmonar derecho. Lo descrito en parenquima basal derecho sugiere hemorragia o infarto. Subclavia derecha aberrante.